Tomografía computada de tórax

Hallazgos:
Examen técnicamente limitado por opacificación subóptima del tronco de la arteria pulmonar, que alcanza hasta 197 UH y artefacto de movimiento hacia las bases. En estas condiciones no se observan defectos de llene en el árbol arterial pulmonar compatibles con trombos. Tronco de la arteria pulmonar de 23 mm de diámetro. Cámaras cardiacas de tamaño conservado, con relación VD/VI < 1. Grandes vasos mediastínicos de calibre y trayecto normal. Ateromatosis cálcica aórtica Linfonodo mediastínico paratraqueal inferior derecho aumentado de tamaño hasta 10 mm. Leve derrame pleural derecho. Pericardio sin alteraciones. Árbol traqueo-bronquial principal permeable. Pulmones hipoinsuflados, con disminución de volumen y atelectasias subsegmentarias en los segmentos basales del lóbulo inferior derecho. No se observan nódulos sospechosos. Catéter venoso central con extremo distal en aurícula derecha. Cambios degenerativos en columna dorsal.

Impresión:
Examen sin evidencias de tromboembolismo pulmonar. Leve derrame pleural derecho. Linfonodo mediastínico aumentado de tamaño, inespecífico.